TC de tórax
Hallazgos: Aorta torácica de calibre y trayecto conservados en todos sus segmentos. Medidas de la aorta: Segmento Medida (mm) Anillo valvular aórtico 29 x 27 Porción sinusal 30 x 32 x 32 Unión sino-tubular 29 x 30 Aorta ascendente 30 x 31 Arco aórtico transverso 27 x 26 Aorta descendente 22 x 24 Aorta a la altura del tronco celíaco 18 x 18 Placa de ateroma parcialmente calcificada en el arco aórtico y subclavia izquierda. Tronco de la arteria pulmonar de 30 mm de diámetro. Corazón de tamaño normal. Vena yugular interna derecha con un área estenótica flanqueada por catéter venoso central. Catéter venoso yugular derecho con su extremo en la vena cava superior. Leve derrame pericárdico. Ambas venas subclavias, troncos venosos, la confluencia y la vena cava superior se ven amplios y permeables. Linfonodos mediastínicos de tamaño normal. Engrosamiento pleural bilateral con placas pleurales calcificadas bilaterales, mayores a izquierda. Leve derrame pleural bilateral. Tráquea y bronquios principales permeables. Tubo traqueal bien posicionado. Condensación casi completa de ambos lóbulos inferiores e imágenes en vidrio esmerilado periféricas en lóbulos superiores, de posible origen inflamatorio-infeccioso. Sonda enteral con su extremo en estómago y con una porción que impresiona enrollada en la orofaringe. Masa en el retroperitoneo de aproximadamente 45 x 81mm en sus ejes transverso y antero-posterior, parcialmente visualizada, que impresiona corresponder a un conglomerado de adenopatías. Se observan lesiones escleróticas en el cuerpo vertebral y elementos posteriores de D4 de aspecto indeterminado.
Impresión diagnóstica: Condensación casi completa de ambos lóbulos inferiores e imágenes en vidrio esmerilado en lóbulos superiores de posible origen inflamatorio-infeccioso. Leve derrame pleural bilateral. Estenosis de la vena yugular derecha. Masa retroperitoneal que impresiona corresponder a un conglomerado de adenopatías. Placas pleurales bilaterales que pueden estar en contexto de enfermedad por asbesto. Lesiones escleróticas en D4 de aspecto indeterminado.